Informe de TC de tórax

Descripción de hallazgos:
Examen técnicamente adecuado, con buena opacificación de la arteria pulmonar y sus ramas. No se observan defectos de llene en el árbol arterial pulmonar compatibles con trombos. Tronco de la arteria pulmonar de 22 mm de diámetro. Cámaras cardiacas aumentadas de tamaño, con relación VD/VI < 1. A nivel del arco aortico, distal a la emergencia de los grandes vasos supraaorticos, se aprecia imagen hipodensa, pediculada, que impresiona corresponder a un trombo. Se observan adenopatías mediastinicas en la ventana aorto-pulmonar, pretraqueales y en el hilio pulmonar izquierdo, de hasta 14 mm de diámetro mayor. Leve derrame pericardico. Leve derrame pleural derecho y de moderada cuantía a izquierda, asociado a atelectasia pasiva adyacente. Árbol traqueo-bronquial principal permeable. Enfisema centrolubulillar y paraseptal bilateral y de predominio en los lóbulos superiores. En los segmentos inferiores del LSI y en la lingula, se aprecia opacidad en vidrio esmerilado, con pequeñas áreas donde tiende a la consolidación, asociado a engrosamiento septal irregular adyacente, de predominio periférico. Consolidación-atelectasica del lóbulo medio. Esqueleto torácico sin lesiones.

Impresión:
Examen sin evidencias de tromboembolismo pulmonar. Imagen sugerente de trombo parietal pediculado del arco aortico. Leve derrame pericardcico. Condensaciones bilaterales. Enfisema centrolobulillar y paraseptal. Consolidación-atelectasica del lóbulo medio.